Informe de TC de tórax

Descripción de hallazgos:
Grandes vasos mediastínicos sin alteraciones. Pequeña placa de ateroma calcificada en arco aórtico. El defecto de llene hipodenso en el arco aórtico (trombo luminal) visible en estudio previo actualmente no se observa. Tronco de la arteria pulmonar de 24 mm de diámetro. Cámaras cardiacas de tamaño conservado, con relación VD/VI < 1. No se observan linfonodos mediastínicos aumentados de tamaño. Superficies pleurales y pericardio sin alteraciones. Árbol traqueo-bronquial principal permeable. Pulmones adecuadamente insuflados, sin imágenes de condensación. Nódulo poligonal paracisural derecho con aspecto de linfonodo de 4,6 mm. Esqueleto torácico sin lesiones traumáticas ni infiltrativas evidentes. Pequeño nódulo hipodenso en lóbulo tiroideo izquierdo de 5 mm.

Impresión:
Pequeña placa de ateroma predominantemente calcificada en arco aórtico con regresión de la imagen de trombo adyacente. Nódulo tiroideo.